Hallazgos:
Tráquea y bronquios permeables de calibre conservado. Parénquima pulmonar sin focos de condensación ni nódulos sospechosos. Bandas atelectásicas basales derechas. Grandes vasos del mediastino de trayecto y calibre conservado. Vía venosa con extremo en aurícula derecha. Corazón de tamaño normal. Leve cantidad de líquido pericárdico. Linfonodos hiliares y mediastínicos de tamaño normal. En el mediastino superior se observa una imagen de partes blandas entre la tráquea y el tronco braquio cefálico derecho, de contornos mal delimitados, de morfología perivascular, que se continúa hacia superior siguiendo el trayecto de la arteria carótida, la cual rodea, lo que puede corresponder a un hematoma. No se observan adenopatías cervicales o axilares.

Impresión:
Atelectasias basales. Hallazgos sugerentes de un hematoma en el mediastino superior y en relación al trayecto de la carótida común derecha.